Descripción de hallazgos: Árbol traqueo-bronquial principal permeable. Pulmones adecuadamente insuflados, sin imágenes de condensación. Opacidades curvilíneas subpleurales en ambos lóbulos superiores, asociado a leve aumento de atenuación en vidrio esmerilado. No se observan focos de condensación. No se observan hallazgos de fibrosis. Pequeño nódulo subpleural de 3 mm en segmento anterior del LSD. Superficies pleurales y pericardio sin alteraciones. Corazón de tamaño normal. Grandes vasos mediastínicos de trayecto y calibre normales. No se observan linfonodos mediastínicos aumentados de tamaño. Esqueleto torácico sin lesiones traumáticas ni infiltrativas evidentes.
Impresión: Opacidades subpleurales de aspecto residual bilateral.